Hallazgos:
Árbol tráqueo-bronquial principal permeable, con secreciones en tráquea. Enfisema centrolobular bilateral, de predominio en lóbulos superiores y más acentuado en la regiones medias y superiores. Fino retículo y engrosamiento septal interlobular bilateral, más acentuado en bases pulmonares y a derecha. No se observan nódulos pulmonares sospechosos. Pequeños granulomas calcificados. No se observa imágenes de condensación, derrame pleural ni neumotórax. Corazón de tamaño normal. Grandes vasos mediastínicos de trayecto y calibre normal. Calcificaciones en aorta, coronarias y vasos supraórticos. No se observa linfonodos mediastínicos aumentados de tamaño.

Impresión diagnóstica:
Enfisema pulmonar y retículo fino bilateral basal, secundario a tabaquismo crónico. Ateromatosis aortocoronaria.